TC DE TÓRAX
ANTECEDENTES CLÍNICOS: Disección aórtica. Endoprótesis el 2006. Se dispone tomografía computada previa del 12 de marzo del 2014 para comparar.
HALLAZGOS: Aorta ascendente y raíz aórtica de calibre normal, con diámetro de aorta tubular ascendente de 33mm. Endoprótesis aórtica a nivel del cayado proximal, en buena ubicación, inmediatamente distal al tronco braquiocefálico, que abarca el cayado, el istmo y la aorta descendente proximal. No se observa desplazamiento ni migración de fragmentos. Disección aórtica tipo B con trombosis en segmento proximal parcial a nivel de endoprótesis Pequeña endofuga tipo IA adyacente a la región proximal de la prótesis, sin variaciones. Se observa flap de disección residual en aorta descendente inmediaramente distal a la endoprótesis, con reflujo retrógrado por el lumen falso, sin cambios. Restante lumen falso permeable que se extiende a través de la aorta descendente hasta aorta abdominal visible. Se identifican algunos puntos de re entrada en la aorta torácica descendente distal. El cayado aórtico y aorta descendente presentan mayor diámetro que en estudio anterior. Las medidas son las siguientes (en paréntesis las medidas previas). Cayado: 76 mm (52 mm). Distal a la prótesis: 54 mm (46 mm). Descendente tercio medio: 50 mm (40 mm). Adyacente a la crura diafragmática: 43 mm (39 mm). No se ha agregado compresión significativa de arterias esplácnicas y renales. Origen de arterias renales izquierdas desde el lumen falso, menor impregnación cortical renal ipsilateral, sin cambios. Tráquea y bronquios permeables. Ascenso de cúpula diafragmática izquierda asocia a atelectasias basales ipsilaterales, sin cambios. No se han agregado áreas de condensación ni lesiones nodulares pulmonares. Arteria pulmonar de calibre normal. Corazón con dilatación ventricular izquierda 55 mm, sin cambios. Tronco vasculares supraaórticos permeables, sin variación. Secuela de trombosis antigua con retracción venosa calcificada yugular interna izquierda. Escasa circulación colateral. No se han agregado adenopatías en mediastino. Glándula tiroides y esófago sin variación. Persisten imágenes quísticas simples en ambos lóbulos hepáticos. No se han agregado lesiones óseas.
IMPRESIÓN DIAGNÓSTICA: Control disección aórtica tipo B tratada con endoprótesis. Aumento significativo de calibre de la aorta torácica, mayor en el cayado. Pequeña endofuga tipo IA sin variaciones. Flap de disección residual y flujo retrógrado en el lumen falso por la región distal de la endoprótesis. Resto del examen sin variación.